Hallazgos: Árbol traqueo-bronquial principal permeable. No se observa imágenes de condensación ni nódulos sospechosos. Superficies pleurales y pericardio sin alteraciones. Corazón de tamaño normal. Grandes vasos mediastínicos de trayecto y calibre normales. Escasas placas de ateroma hipodensas en aorta descendente. No se observa linfonodos mediastínicos aumentados de tamaño. Esqueleto torácico sin lesiones. Espondilosis en segmentos dorsales medios. Pequeña hernia hiatal por deslizamiento.
Impresión: Pequeña hernia hiatal. Resto sin hallazgos significativos.